Tomografía computada de tórax
Hallazgos: Examen técnicamente adecuado, con buena opacificación de la arteria pulmonar y sus ramas. Defecto de llene hipodenso en la rama para los segmentos basales del lóbulo inferior derecho de la arteria pulmonar, que se extiende a las ramas para los segmentos basal posterior y lateral del lóbulo inferior derecho. Tronco de la arteria pulmonar de 26 mm de diámetro. Cámaras cardiacas de tamaño conservado, con relación VD/VI < 1. Grandes vasos mediastínicos con disposición normal. No se observa linfonodos mediastínicos aumentados de tamaño. Superficies pleurales y pericardio sin alteraciones. Árbol traqueo-bronquial principal permeable. Se observan dos focos de relleno alveolar de aspecto heterogéneo en el segmento posterior del lóbulo superior derecho y los segmentos basal posterior y basal lateral del lóbulo inferior derecho sugerentes de infarto pulmonar. Esqueleto torácico sin lesiones traumáticas ni infiltrativas evidentes.
Impresión diagnóstica: Tromboembolismo pulmonar en ramas para los segmentos basales del lóbulo inferior derecho asociado a infartos pulmonares derechos.